Informe de TC de tórax
Descripción de hallazgos: Examen técnicamente adecuado, con buena opacificación de la arteria pulmonar y sus ramas. Se identifican defecto de llene en rama segmentaria anterior del LSI y otros dudosos en ramas segmentarias del LII, compatibles con trombosis de aspecto agudo. Tronco de la arteria pulmonar de 29 mm de diámetro. Cámaras cardiacas de tamaño conservado. Grandes vasos mediastínicos de trayecto y calibre conservado. Ateromatosis calcificada del arco, segmento descendente y vasos supraaórticos. Catéter venoso central yugular derecho sin cambios posición. No se observan linfonodos mediastínicos mayores de 10 mm. Superficies pleurales y pericardio sin alteraciones. Tráquea y bronquios principales permeables. Focos de condensación-atelectasia de los segmentos basales de ambos lóbulos inferiores. Patron de atenuacion en mosaico en ambos pulmones tipo perfusión. Nódulo sólido de bordes espiculados de 12 mm, en el segmento superior del lóbulo inferior derecho, que provoca discreta retracción del plano cisural. Esqueleto torácico sin lesiones óseas de aspecto agresivo. En la porción visible del abdomen se identifica un áreas hipodensas en ambos riñones mayores a izquierda sugerentes de lesiones quisticas. Ascenso de la cupula frenica derecha.
Impresión diagnóstica: Tromboembolismo pulmonar segmentario, de aspecto agudo en las regiones descritas. Focos de condensación - atelectasia de los segmentos basales de ambos lóbulos inferiores. Nódulo sólido en el segmento superior del lóbulo inferior derecho, de aspecto sospechoso.